Tomografía computada de tórax

Descripción de hallazgos:
Artefacto por movimiento respiratorio. Árbol traqueo-bronquial principal permeable. Pequeño traqueocele posterolateral derecho. Pulmones adecuadamente insuflados, sin imágenes de condensación ni nódulos sospechosos. Superficies pleurales y pericardio sin alteraciones. No se observa derrame pleural ni neumotórax. Corazón de tamaño normal. Grandes vasos mediastínicos de trayecto y calibre normales. No se observa linfonodos mediastínicos aumentados de tamaño. Fracturas no desplazadas, de aspecto reciente, de los arcos anteriores de la 4ta y 5ta costillas derechas. Imagen quística redondeada de hasta 21 mm en el segmento VI del hígado.

Impresión diagnóstica:
Fracturas costales no desplazadas, de aspecto reciente, de los arcos anteriores de la 4ta y 5ta costillas derechas. Quiste hepático.